TC DE TÓRAX
HALLAZGOS: Examen limitado por artefacto de movimiento. Árbol traqueo-bronquial principal permeable. Pulmones hipoinsuflados, sin imágenes de condensación. Nódulo de 6 mm subpleural en el LMD, de configuración triangular, con el aspecto de linfonodo intrapulmonar. Algunas áreas difusas opacidad difusa en vidrio esmerilado, que puede estar en contexto de Superficies pleurales y pericardio sin alteraciones. Corazón aumentado de tamaño. Grandes vasos mediastínicos de trayecto y calibre normales. No se observan linfonodos mediastínicos aumentados de tamaño. Esqueleto torácico sin lesiones traumáticas ni infiltrativas evidentes.
IMPRESIÓN: Opacidades difusas en vidrio esmerilado, que pueden estar en contexto de hipoinsuflación. Nódulo pulmonar subpleural, con el aspecto de linfonodo intrapulmonar. Cardiomegalia.